Tomografía computada de tórax
Hallazgos: Aorta torácica de calibre normal. Mide 32 mm en el segmento ascendente y 25 mm el segmento descendente. Calcificación moderada del plano de la válvula aórtica. No hay calcificación de la aorta ascendente. Mínima calcificación del arco aórtico. La aorta descendente, sin calcificaciones. Calcificación leve de los tres vasos coronarios. Pericardio fino, sin derrame. No hay contacto directo entre estructuras cardio vasculares mayores y cara posterior del esternón.
Impresión: Moderada esclerosis calcificada de la válvula aórtica. Mínimo ateroma calcificado de la aorta torácica, sin calcificaciones en zona de canulación.